Tomografía computada de tórax

Hallazgos:
Árbol tráqueo-bronquial principal permeable. Grandes vasos mediastínicos de trayecto y calibre normal. Pulmones bien insuflados, sin imágenes de condensación. Se observan dos nódulos sólidos de 3 y 4 mm respectivamente en el segmento lateral del lóbulo medio otro nódulo de 3 mm en el segmento basal posterior del lóbulo inferior izquierdo. Bandas atelectásicas del lóbulo inferior izquierdo. No se observa derrame pleural. Adenopatías paraesoficas, de 22 mm de diámetro mayor a nivel del arco aortico, otra de 33 mm a nivel de la carina y otros retrocrurales de 23 mm de diámetro. Corazón de tamaño normal. Cambios degenerativos de la columna dorsal

Impresión:
Nódulos pulmonares de naturaleza inderterminada. Adenopatias mediastínicas paraesofagicas y retrocrurales.